TC de tórax
Hallazgos: Adquisición en espiración. Ascenso del hemidiafragma derecho. Tubo endotraqueal con extremo distal a 30 mm de la carina. Han aparecido opacidades en vidrio esmerilado predominantemente periféricas en los segmentos apical y posterior del LSD, superior del LID y, en menor medida, en LSI. Atelectasia total del LII y casi completa del LID. Atelectasia parcial de la língula. Moderado derrame pleural izquierdo de mayor cuantía, de distribución concéntrica irregular y con bordes convexos, que se asocia a leve realce de las hojas con el medio de contraste, como signos de organización. Ha aparecido leve-moderado derrame pleural derecho, de distribución libre. Corazón de tamaño normal. Pericardio fino. Tronco de la arteria pulmonar mide 31 mm (previo 24 mm). Restante grandes vasos mediastínicos de trayecto y calibre normal. Adenopatías retropectorales izquierdas de centro hipodenso, de hasta 11 mm de eje corto. No se observa adenopatías mesentéricas. Nódulo tiroideo izquiedo parcialmente exofítico de 8 mm. Catéter venoso epicutáneo derecho con extremo distal en vena cava superior. Se ha retirado el catéter venoso subclavio izquierdo. Se ha retirado el tubo pleural izquierdo. Sonda enteral con extremo distal en unión gastroesofágica. Edema de las partes blandas de la pared torácica dorsal posterior. No se observa lesiones óseas destructivas. Cambios degenerativos en columna dorsal.
Impresión diagnóstica: Hallazgos pulmonares altamente sugerentes de neumonía por COVID-19. Moderado derrame pleural izquierdo, de mayor cuantía y con signos de organización, asociado a adenopatías retropectorales ipsilaterales. Reaparición de leve-moderado derrame pleural derecho. Atelectasia total del LII y casi completa del LID. Ha aparecido dilatación del tronco de la arteria pulmonar, que puede estar en contexto de hipertensión pulmonar. Nódulo tiroideo izquierdo.